Tomografía computada de tórax
Hallazgos: Tráquea y bronquios principales permeables. Leve engrosamiento bronquial perihiliar. No se observan focos de condensación pulmonar. Al menos 7 nódulos pulmonares bilaterales, los de mayor tamaño en el segmento superior del lóbulo inferior izquierdo, de 10 mm (imagen 137) y del segmento medial del lóbulo medio, de 7 mm (imagen 186). Atelectasias subsegmentarias bibasales. Pleura y pericardio sin alteraciones. Corazón aumentado de tamaño extensa de las cuatro cámaras. Calcificaciones coronarias. Grandes vasos mediastínicos de trayecto normal. El tronco la arteria pulmonar se observa dilatado, mide hasta 40 mm. Ateromatosis aórtica y vasos supraaórticos. Adenopatía subclavicular izquierdo, de 15 mm, retropectorales bilaterales de hasta 16 mm a izquierda y 20 mm a derecha. Aumento de volumen de las partes blandas circundantes a la articulación glenohumeral izquierda, con calcificaciones en su espesor y un rasgo de fractura de aspecto crónico en el aspecto posterior de la cabeza femoral, acompañado de irregularidad de la cortical ósea de ésta, de aspecto inespecífico. Múltiples imágenes líticas en elementos posteriores y cuerpos vertebrales dorsales. Incidentalmente en porciones visibles de abdomen se observa disminución de tamaño o de ambos riñones, con múltiples imágenes hipodensas con aspecto de quistes, no caracterizables en este estudio.
Impresión diagnóstica: Nódulos pulmonares bilaterales, inespecíficos. Pueden ser secundarios. Lesiones líticas múltiples en elementos posteriores y cuerpos vertebrales dorsales, pueden ser secundarios. Adenopatía subclavicular izquierda y retropectorales bilaterales, inespecíficas. Cardiomegalia. Dilatación del tronco de la arteria pulmonar, que puede estar en contexto de hipertensión pulmonar. Aumento de volumen de las partes blandas circundantes a la articulación glenohumeral izquierda, inespecíficas. Se acompañan de un rasgo de fractura del aspecto posterior de la cabeza humeral, de aspecto crónico.